Hallazgos:
Árbol tráqueo-bronquial principal permeable. Han aparecido algunos nodulos pulmonares nuevos y varios de los preexistentes han aumentado de tamaño. Han aumentado de tamaño las adenopatías paratraqueales superior, inferior y subcarinales, aortopulmonares, paraaórticos y en ambos hilios pulmonares. Grandes vasos mediastínicos de trayecto y calibre normal. No se observa derrame pleural ni derrame pericárdico. Corazón de tamaño normal. Persiste una lesión lítica bien delimitada en el tercer arco costal derecho y una lesión esclerótica en el quinto arco costal anterior derecho, sin cambios. Han aparecido otras lesiones escleróticas y líticas en el esqueleto. Ha aparecido un contorno nodular esplénico de 3 cm. Lesiones focales hepáticas en mayor número que en examen previo

Impresión:
Lesiones nodulares pulmonares y adenopatías mediastinicas e hiliares, las que han aumentado en número y tamaño con respecto a examen previo Aumento del compromiso óseo al comparar con examen anterior. Lesiones focales hepáticas y esplénicas en mayor número que en estudios previos. Dado la evolución de los hallazgos se sugiere considerar diagnósticos alternativos.